Descripción de hallazgos:
Tubo pleural derecho con extremo distal en el ápice del espacio pleural. Adyacente al trayecto de ingreso se observa moderado enfisema de partes blandas extendiéndose hacia región cervical derecha y mediastino superior. Árbol traqueo-bronquial principal permeable. Leve engrosamiento bronquial difuso, secreciones en el lumen de la tráquea, en bronquios fuentes y vía aérea distal. No se observa imágenes de condensación ni nódulos pulmonares sospechosos. Atelectasia pasiva parcial del segmento basal anterior del lóbulo inferior derecho, asociado a leve neumotórax. Pequeñas imágenes cistoídeas aéreas de pared fina subpleurales en el ápice derecho, que no superan los 2 mm. Superficies pleurales y pericardio sin alteraciones. Corazón de tamaño normal. Grandes vasos mediastínicos de calibre conservado. Placas de ateroma parcialmente calcificadas en el arco aórtico. No se observa adenopatías mediastínicas, hiliares ni axilares. Esqueleto torácico sin lesiones traumáticas ni infiltrativas evidentes. Espondilosis dorsal. Quiste renal derecho de aspecto simple. Litiasis renal izquierda de 5 mm ubicado en grupo calicial medio. Hallazgos: Leve neumotórax derecho drenado. Neumomediastino y moderado enfisema de partes blandas cervicotorácico derecho. Ateromatosis aórtica. Nefrolitiasis izquierda. Quiste simple renal derecho.